HALLAZGOS:
Árbol tráqueo-bronquial principal permeable. Grandes vasos mediastínicos de trayecto y calibre normal. Línea venosa en aurícula derecha. Aumento de tamaño del timo. Pulmones bien insuflados, sin sombras de condensación ni nódulos. No se observa derrame pleural. No se observa linfonodos mediastínicos aumentados de tamaño. Corazón de tamaño normal. No se observa derrame pericardico.

IMPRESIÓN:
Aumento de tamaño del timo, posiblemente por hiperplasia.